INFORME DE TC DE TÓRAX

DESCRIPCIÓN DE HALLAZGOS:
Árbol tráqueo-bronquial principal permeable. Grandes vasos mediastínicos de trayecto y calibre normal. Pulmones bien insuflados, sin sombras de condensación. Nódulo subpleurales de 3mm en segmento apicoposterior del LSI. Nódulo de 2 mm en segmento anterior de lóbulo superior izquierdo. Nódulo calcificado de 2 mm en segmento basal posterior de LII No se observa derrame pleural. Linfonodos mediastínicos de tamaño normal. Corazón de tamaño límite superior de las cavidades izquierdas

IMPRESIÓN:
Pequeños nódulos pulmonares de naturaleza indeterminada. Se sugiere controlar.